Hallazgos:
Árbol tráqueo-bronquial principal permeable. Pulmones bien insuflados, sin imágenes de condensación. Nódulo subpleural de 4 mm en segmento basal lateral del LID, otro de similares características de 4 mm en segmento apicoposterior del LSI. Banda atelectásica lingular inferior. Tenues bandas atelectásicas en segmentos basales bilaterales. No se observa derrame pleural. No se observa linfonodos mediastínicos aumentados de tamaño. Grandes vasos mediastínicos de trayecto y calibre normal. Arteria subclavia derecha aberrante como variante. Corazón de tamaño normal. Aumento de volumen de la región cervical inferior por lesión de estirpe adiposa.

Impresión diagnóstica:
Nódulos pulmonares bilaterales de naturaleza indeterminada. Bandas atelectásicas en segmento lingular inferior y segmentos basales bilaterales.